TC de tórax
Hallazgos: Traquea y bronquios principales permeables, de calibre conservado. Leve engrosamiento de las paredes bronquiales. Campos pulmonares sin imágenes de condensación. No se identifican nódulos pulmonares sospechosos. Fenómenos atelectásicos bibasales. Leve dilatación de bronquios del lóbulo medio. No se observa derrame pleural. Corazón de tamaño normal. No se observa derrame pericárdico. Calcificaciones valvulares aórtica y en el anillo de la mitral. Grandes vasos mediastínicos de calibre y trayecto conservados. Ateromatosis cálcica de la aorta y de troncos supraaórticos y arterias coronarias. No se identifican linfonodos mediastínicos aumentados de tamaño. Algunos divertículos en colon ascendente y descendente, sin signos de complicación en los cortes evaluados. Esqueleto óseo torácico sin lesiones destructivas.
Impresión: Bandas atelectásicas basales subsegmentarias. Aterosclerosis aórtica y coronaria.